TC de tórax
Hallazgos: Árbol traqueo-bronquial principal permeable. Nódulo de 9 mm en el segmento basal posterior del LID (imagen 103). Leve dilatación bronquial y foco de enfisema en el segmento anterior de lóbulo superior derecho. Superficies pleurales y pericardio sin alteraciones. Corazón de tamaño normal. Grandes vasos mediastínicos permeables y de calibre conservado. Arteria pulmonar de diámetro normal, mide 21 mm. Aorta de calibre normal. No se observa linfonodos mediastínicos mayores de 10 mm de diámetro. Esqueleto torácico sin lesiones traumáticas ni infiltrativas evidentes.
Impresión: Nódulo pulmonar del LID de naturaleza indeterminada.